Hallazgos: Árbol tráqueo-bronquial principal permeable. Grandes vasos mediastínicos de trayecto y calibre normal. Densidades irregulares de aspecto cicatricial en el segmento apical del lóbulo superior derecho. La formación quistica en el segmento apicoposterior del lóbulo superior izquierdo ha aumentado de tamaño respecto a examen previo, actualmente mide 36 mm en su diámetro mayor. Su pared es fina y de superficie lisa, por lo que este aumento de tamaño no parece ser secundario a destrucción de parénquima, sino a atrapamiento aéreo. Ha disminuido significativamente el halo de vidrio esmerilado y ha aparecido una pequeña área de condensación adyacente hacia medial y pequeños nódulos centrolobulillares. Persiste el compromiso parenquimatoso pulmonar caracterizado por densidades reticulares intralobulillares, asociadas a bronquiolectasias por tracción, con predominio en los lóbulos inferiores, mayor a izquierda. Imágenes similares se observan en el lóbulo medio y língula. No se observa panalización. Pequeños nódulos pulmonares derechos de hasta 4 mm. No se observa derrame pleural. Linfonodos mediastínicos hasta 11 mm de diámetro. Corazón de tamaño normal. Ateromatosis cálcica de la aorta, ramas principales y arterias coronarias. Calcificación de válvula mitral. Suturas de esternotomía continuas.
Impresión diagnóstica: Enfermedad pulmonar difusa con elementos de fibrosis asociada a colagenopatía. La lesión quistica del lóbulo superior izquierdo ha aumentado de tamaño, posiblemente corresponde a un neumatocele secundario a infección . Se sugiere controlar. Nódulos pulmonares de naturaleza indeterminada.